TC de tórax

Descripción de hallazgos:
Árbol tráqueo-bronquial principal permeable. Pequeño traqueocele posterolateral superior derecho. No se observa imágenes de condensación. No se observa derrame pleural ni neumotórax. Grandes vasos mediastínicos de trayecto y calibre normales. Corazón de tamaño normal. No se observa linfonodos mediastínicos aumentados de tamaño.

Impresión diagnóstica:
Examen sin hallazgos significativos.